Informe de TC de tórax

Hallazgos:
Vía aérea principal permeable. Leve engrosamiento septal en los lóbulos superiores y algunas tenues opacidades en vidrio esmerilado perihiliares. No se observa focos de condensación ni nódulos pulmonares sospechosos. Pequeño nódulo pulmonar sólido de 3 mm en el segmento anterior del lóbulo superior derecho (imagen 131). Nódulos calcificados pulmonares apicales derechos, benignos. Derrame pleural bilateral moderado, mayor que en examen previo, con densidad de agua y sin signos de organización. Atelectasia parcial de los lóbulos inferiores. Grandes vasos mediastínicos permeables. Leve dilatación del tronco arteria pulmonar, mide 31 mm. Placas de ateroma calcificadas parietales aórticas y en troncos supraaórticos. Corazón aumentado de tamaño, con mayor dilatación de las cámaras izquierdas. Calcificaciones coronarias. Leve cantidad líquido pericárdico. No se observa adenopatías. Marcapasos en hemitórax anterior derecho, con extremos de electrodos en orejuela derecha y en VD en la pared septal a nivel del tercio basal. Fracturas costales anteriores derechas, con signos de consolidación en evolución. No se observa lesiones óseas infiltrativas. Posible secuela de fractura de la apófisis transversa izquierda de L2.

Impresión diagnóstica:
Moderado derrame pleural bilateral, mayor que en examen previo. Algunos signos de congestión pulmonar. Cardiomegalia. Leve derrame pericárdico. Leve dilatación de la arteria pulmonar. Ateromatosis aortocoronaria. Fracturas costales derechas.